Descripción de hallazgos: Tráquea y bronquios principales permeables. Pulmones adecuadamente insuflados. No se observan focos de condensación ni nódulos mayores a 5 mm. Mínimo reticulado se posterior bilateral Pleura y pericardio sin alteraciones. Corazón de tamaño normal. Aorta y grandes vasos mediastínicos de calibre y trayecto habituales. No se identifican adenopatías mediastínicas. Espondilosis dorsal.
Impresión diagnóstica: Leve reticulado subpleural bilateral inespecífico.